Informe de TC de tórax
Hallazgos: Árbol traqueo-bronquial principal permeable. Se observa bronquiectasias cilíndricas en los segmentos basales del lóbulo inferior derecho. Pulmones adecuadamente insuflados, sin imágenes de condensación. Se identifican algunos quistes enfisematosos aislados, el de mayor tamaño se ubica en el segmento anterior del lóbulo superior izquierdo, mide hasta 11 mm de diámetro mayor. Superficies pleurales y pericardio sin alteraciones. Aorta de trayecto elongado. Placas de ateroma calcificadas a nivel aórtico, en el origen del tronco braquiocefálico, en el origen de la subclavia izquierda y a nivel de arterias coronarias. No se observan adenopatías mediastínicas. No se observan colecciones ni signos de neumomediastino. No se identifica engrosamiento parietal a nivel esofágico. La imagen aérea visualizada en la radiografía corresponde al esófago. Signos de espondilosis dorsal multisegmentaria. Signos sugerentes de nefropatía crónica.
Impresión: Bronquiectasias cilíndricas en los segmentos basales del lóbulo inferior derecho. Ateromatosis aórtica, de vasos supraaórticos y arterias coronarias.